Descripción de hallazgos:
Árbol traqueo bronquial principal permeable. Leve engrosamiento de la vía aérea. Nódulo adosado en cisura menor de 4 mm (imagen 126) compatible con un linfonodo. Patrón de atenuación en mosaico que se acentúa en espiración y se relaciona a leve disminución de la vascularización en zonas de menor densidad compatible con mosaico de perfusión por atrapamiento aéreo. Tenue retículo intralobulillar en el aspecto declive de ambas bases pulmonares, lo que puede estar en el contexto de hipoinsuflación. Superficies pleurales y pericardio sin alteraciones. Corazón de tamaño normal. Grandes vasos mediastínicos de calibre y trayecto normales. Linfonodos mediastínicos de tamaño normal. Linfonodo hiliar derecho levemente aumentado de tamaño. Cage intersomático C5-C6. No se observan lesiones óseas traumáticas ni destructivas.

Impresión:
Tenue patrón en mosaico y cambios obstructivos de la vía aérea distal. Si bien plantea el diagnóstico de una enfermedad de la vía aérea distal, una alveolitis extrínseca subaguda podría tener un patrón similar de presentación.